Hallazgos: Tráquea y bronquios principales permeables. Bandas de aspecto cicatricial en el vértice de ambos lóbulos superiores. Escasas imágenes de enfisema centrolobulillar. Densidades reticulares periféricas en ambos lóbulos inferiores y finas bandas atelectásicas. Nódulo sólido de 10 milímetros de diámetro en el lóbulo superior derecho (imagen 65). Aorta de trayecto y calibre normal, con cambios ateromatosos difusos que comprometen también los vasos supraaórticos. Tronco de la arteria pulmonar de calibre normal. No se observa linfonodos mediastínicos aumentados de tamaño. Corazón de tamaño normal. Pericardio fino. Calcificaciones en arterias coronarias. Osteopenia difusa. Aplastamiento de los cuerpos vertebrales L1 y L2 , con discreto abombamiento del muro posterior de L1 lo que estrecha del canal raquídeo.
Impresión diagnóstica: Nódulo sólido de naturaleza indeterminada en el lóbulo superior derecho. Enfisema pulmonar leve. Densidades reticulares corticales inespecíficas en lóbulos inferiores. Ateromatosis aortocoronaria. Fractura por aplastamiento de las vértebras lumbares L1 y L2